TC de tórax
Hallazgos: Árbol traqueo-bronquial principal permeable. Pulmones adecuadamente insuflados. Se observan un nódulo de 5 mm en el segmento basal posterior LID, de 4 mm en el segmento basal lateral del LID y de 3 mm en el segmento basal posterior del LII. Superficies pleurales y pericardio sin alteraciones. Corazón de tamaño normal. Grandes vasos mediastínicos permeables, de calibre normal. Ateromatosis cálcica del arco aórtico y de las arterias coronarias. Adenopatía paracardiaca derecha de 9 mm. Restantes linfonodos mediastínicos de tamaño normal. Esqueleto torácico sin lesiones. Signos de daño hepático crónico con lesiones focales hepáticas compatibles con hepatocarcinoma y signos de hipertensión portal, ya visualizados en TC de abdomen y pelvis del 19-02-2013.
Impresión: Pequeños nódulos pulmonares de naturaleza indeterminada. Adenopatía paracardiaca derecha. Ateromatosis cálcica del arco aórtico y de las arterias coronarias.